INFORME DE TC DE TÓRAX
HALLAZGOS: Han aparecido opacidades en vidrio esmerilado en forma difusa en ambos campos pulmonares (antecedente de lavados broncoalveolares repetidos), , asociado a estructuras ramificadas controlobulillares con configuración en árbol en brote. Han desaparecido algunos focos de condensación lobullillares y han aparecido bandas atelectásicas y focos de condensación en los lobulos inferiores.. Árbol tráqueo-bronquial principal permeable. Tubo endotraqueal bien posicionado. Grandes vasos mediastínicos de trayecto y calibre normal. Leve derrame pleural derecho. No se observa linfonodos mediastínicos aumentados de tamaño. Corazón de tamaño normal.